TC de tórax

Descripción de hallazgos:
Vía aérea principal permeable. No se observa imágenes de condensación ni nódulos sospechosos. Nódulo intracisural derecho de 6 mm (imagen 128), compatible con linfonodo y nódulo de 5 mm en el segmento lingular (134), con prolongación cisural, posiblemente también linfonodo. Superficies pleurales y pericardio sin alteraciones. Corazón de tamaño normal. Grandes vasos mediastínicos de trayecto y calibre normales, permeables. El tronco arteria pulmonar mide 22 mm. No se identifica linfonodos mediastínicos ni axilares aumentados de tamaño. No se observa lesiones óseas traumáticas ni destructivas.

Impresión:
Examen sin hallazgos de significado patológico.